Informe de TC de tórax
Hallazgos: Árbol traqueo-bronquial principal permeable. Bronquiectasias cilíndricas bilaterales, en todos los lóbulos, agrupadas en el lóbulo medio y língula y asociado a atelectasia parcial. Impactaciones mucosas en el lóbulo medio. Atelectasia subsegmentarias basales posteriores bilaterales. No se observa imágenes de condensación. No se observa nódulos sospechosos. Superficies pleurales y pericardio sin alteraciones. Corazón de tamaño normal. Grandes vasos mediastínicos de trayecto y calibre normales. No se observan linfonodos mediastínicos aumentados de tamaño. Esqueleto torácico sin lesiones.
Impresión: Bronquiectasias bilaterales.